TC de tórax
Hallazgos: Árbol tráqueo bronquial principal permeable. Pulmones adecuadamente insuflados, sin imágenes de condensación. Imagen nodular subsólida de 7 mm en el segmento basal lateral del lóbulo inferior izquierdo (imagen 190, serie 1). Pequeño nódulo de 3 mm en el segmento posterior del lóbulo superior derecho (imagen 131). Bandas parenquimatosa de aspecto cicatricial basal posterior derecha. Nódulo calcificado en el segmento medial del lóbulo medio, benigno. Superficies pleurales y pericardio sin alteraciones. Corazón de tamaño normal. Grandes vasos mediastínicos de trayecto y calibre normales. Calcificaciones parietales aórticas y en troncos supraaórticos. Nuevo paracardíaco derecho de 7 mm. Pequeña hernia hiatal por deslizamiento. Esqueleto torácico sin lesiones infiltrativas ni traumáticas evidentes.
Impresión: Nódulo subsólido en el lóbulo inferior izquierdo, de naturaleza indeterminada. Se sugiere controlar en 3 - 6 meses. Pequeña adenopatía paracardíaca derecha, inespecífica. Hernia hiatal. Ateromatosis aórtica.